Tomografía computada de tórax

Hallazgos:
Tráquea y bronquios principales permeables. Nódulo sólido de 7 mm en lóbulo inferior derecho y de morfología aplanada (imagen 145), sin cambios. Pudiera corresponder a un linfonodo intrapulmonar. Los restantes nódulos pericisurales descritos tampoco muestran cambios No han aparecido nuevos nódulos. Aumento en densidad y número de los tenues focos de vidrio esmerilado, de predominio superior y periférico. Escasos focos de vidrio de ubicación peribronquial en lóbulos inferiores. Discreto aumento del engrosamiento liso de los septos y que predomina en lóbulos superiores. No se observan bronquiectasias por tracción, retículo ni panal. Enfisema paraseptal mínimo. No se identifica derrame pleural ni pericárdico. Corazón de tamaño normal. Grandes vasos mediastínicos de calibre conservado. No se aprecian linfonodos mediastínicos, hiliares ni axilares aumentados de tamaño. No se observan lesiones óseas traumáticas ni destructivas.

Impresión:
Nódulo pulmonar derecho sin cambios (desde 2017). Aumento de los focos de vidrio esmerilado bilaterales de predominio superior asociado a engrosamiento liso septal, de aspecto inespecífico. Este compromiso intersticial pudiera estar relacionado a enfermedad del colágeno. Enfisema pulmonar mínimo.